TC de tórax
Hallazgos: Vía aérea central principal permeable. Áreas y focos de opacidad en vidrio esmerilado en todos los lóbulos pulmonares de predominio central y algunas peribronquiales, con mayor compromiso de lóbulos superiores e inferiores. Asocia leve engrosamiento liso de los septos, más evidente hacia las bases. Corazón de tamaño normal. Calcificaciones en vasos coronarios. Pericardio sin derrame significativo. Grandes vasos mediastínicos de trayecto y calibre conservado. Calcificaciones parietales en aorta y troncos supraaórticos. Superficie pleural sin alteraciones. Linfonodos mediastínicos menores de 10 mm. Esqueleto torácico sin lesiones agresivas evidentes.
Impresión: Hallazgos altamente sugerentes de neumonía covid 19. Ateromatosis aórtica, coronaria y de vasos supraaórticos.